TC de tórax
Hallazgos: Vía aérea central permeable. Parénquima pulmonar de volumen y arquitectura conservados, presentando finas opacidades centrolobulillares de predominio en lóbulos superiores, con aspecto de bronquiolitis respiratoria. No observo nódulos pulmonares sospechosos ni áreas de condensación. Superficies pleurales, pericardio sin alteraciones. Corazón y vasos mediastínicos de calibre y trayecto normales. No observo adenopatías hiliares o mediastínicas. Calcificación ateromatosa leve de la aorta y coronarias. No hay lesiones óseas destructivas.
Impresión diagnóstica: Signos de bronquiolitis respiratoria. Ateromatosis aortocoronaria.